TC de tórax
Hallazgos: Árbol traqueo-bronquial principal permeable. Con algunas secreciones traqueales altas. No se observa imágenes de condensación ni nódulos sospechosos mayores de 4 mm. Atelectasia subsegmentaria basal posterior izquierda. Tenue de enfisema centrolobulillar. Superficies pleurales y pericardio sin alteraciones. Corazón de tamaño normal. Grandes vasos mediastínicos de trayecto y calibre normales. Imágenes nodulares ovaladas sugerente de adenopatías paracardíacas derecha de 7 x 14 mm y 5 x 12 mm, prominentes linfonodos mediastínicos y axilares bilaterales de hasta 9 mm en el eje menor. Esqueleto torácico sin lesiones infiltrativas evidentes.
Impresión: Atelectasia subsegmentaria basal posterior izquierda. Leve enfisema pulmonar. Imágenes nodulares paracardíacas derechas, sugerentes de adenopatías.